Hallazgos:
Árbol traqueo-bronquial principal permeable. Pulmones sin imágenes de condensación. Nódulo pulmonar conocido de 3 mm en el lóbulo superior derecho, sin cambios (imagen 76). No han aparecido otros nódulos. Superficies pleurales y pericardio sin alteraciones. Corazón de tamaño normal. Ateromatosis coronaria calcificada. Grandes vasos mediastínicos de calibre y trayecto normales. Leve disminución de tamaño de linfonodos cervicales inferiores conocidos y del linfonodo paraesofágico inferior izquierdo. Foco esclerótico de 10 mm en el cuerpo vertebral de T12, sin cambios. No se observan lesiones óseas destructivas. Catéter con reservorio con extremo distal insinuado en aurícula derecha.

Impresión:
Pequeño nódulo pulmonar de LSD, sin cambios. Disminución de tamaño de linfonodos cervicales y periesofágico. Ateromatosis coronaria.